Hallazgos: Tráquea ay bronquios principales permeables, de calibre normal. Escasas secreciones traqueales. Han disminuido significativamente la mayoría de los nódulos pulmonares descritos previamente, los más evidentes en el segmento basal posterior y basal lateral del LII y en la cisura de ese lado, el que mide 7 mm. No se observan nuevos nódulos ni focos de condensación. Las adenopatías mediastínicas e hiliares descritas han remitido casi en su totalidad, con persistencia de algunas hiliares izquierdas de hasta 9 mm. Se observan linfonodos de tamaño normal a nivel paratraqueal derecho, de hasta 6 mm de diámetro menor, supraclaviculares y en regiones axilares de hasta 8 mm. Vasos mediastínicos permeables. La arteria pulmonar presenta calibre en límite normal-alto, de 29 mm. Calcificaciones parietales aórticas. Corazón de tamaño normal. No se observa derrame pleural ni pericárdico. Estructura ósea sin hallazgos significativos.
Impresión: Remisión casi completa de las adenopatías mediastínicas e hiliares y de los nódulos pulmonares descritos previamente. Ateromatosis aórtica.